Hallazgos: Árbol traqueo bronquial principal permeable. No observo focos de consolidación. Escaso engrosamiento del intersticio intralobulillar, subpleural, inespecífico. Mínimo enfisema centroacinar. Atelectasias subsegmentarias bibasales. No observo derrame pleural. Corazón de tamaño normal. No observo derrame pericárdico. Aorta ascendente aumentada de calibre, mide hasta 44 mm. El tronco de la arteria pulmonar de calibre normal. Placas de ateroma calcificadas aórticas y de arterias coronarias. No observo linfonodos mediastínicos o hiliares aumentados de tamaño. No se observan adenopatías cervicales inferiores o axilares. Hernia hiatal gastroesofágica por deslizamiento. Pequeña hernia de diafragmática posterior derecha con contenido adiposo. Fractura antigua de clavícula izquierda con reabsorción de los extremos de la fractura.
Impresión: Mínimo enfisema pulmonar. Atelectasia subsegmentarias bibasales. Pequeña hernia hiatal por deslizamiento. Ateromatosis aórtica y de arterias coronarias. Dilatación de aorta ascendente.